DESCRIPCIÓN DE HALLAZGOS:
Enfisema pulmonar severo de leve mayor cuantía con respecto a estudio previo, heterogéneo de predominio en lóbulos superiores. Tráquea con morfología “en vaina de sable”, bronquios principales permeables y sin lesiones luminales. En el segmento posterior del lóbulo superior derecho se observa una opacidad de forma irregular, espiculada de 14 mm adosada a la cisura, que no era evidente en estudio previo. Pequeños focos de consolidación peribronquial en lóbulo inferior derecho. Las opacidades en vidrio esmerilado persisten sin variacion. Calcificaciones aórticas y coronarias y en el plano de la válvula mitral. Aorta torácica de calibre normal al igual que la arteria pulmonar. Corazón de tamaño normal. Ganglios aumentados de tamaño en ubicación paratraqueal derecha, de hasta 12 mm, no confluentes, sin cambios. No hay derrame pleural ni pericárdico.

IMPRESIÓN DIAGNÓSTICA:
Opacidad nodular espiculada en lóbulo superior derecho, en el diagnóstico diferencial se puede plantear una lesión inflamatoria versus neoplásica. Se sugiere control con tomografía computada en 3 meses. Moderado enfisema, signos de componente de neumonia escamativa sin cambios. Adenopatías mediastínicas, estables desde el estudio previo. Enfisema pulmonar con leve progresión respecto a estudio previo.